Tomografía computada de tórax

Hallazgos:
Tráquea y bronquios principales permeables, de calibre normal. Numerosos focos en vidrio esmerilado bilaterales de predominio periférico, con mayor compromiso en los lóbulos inferiores, asociado a algunas bandas subpleurales con leve dilatación y distorsión de estructuras bronquiales sugiriendo algún grado de organización. No se observa derrame pleural ni neumotórax. Adenopatía paratraqueal derecha inferior y subcarinal de hasta 16 mm. Corazón de tamaño normal. Sin derrame pericárdico. Tronco de la arteria pulmonar de 32 mm.. Aorta de calibre normal. Calcificacion leve en el plano valvular aórtico. Disminución difusa de la densidad del parénquima hepático compatible con esteatosis. Pequeña hernia hiatal por deslizamiento.

Impresión:
Hallazgos altamente sugerentes de neumonía por covid. Adenopatías mediastínicas. Leve dilatación del tronco de la arteria pulmonar. Esteatosis hepática. Hernia hiatal.